Tomografía computada de tórax

Hallazgos:
Adecuada opacificación de la aorta torácica y sus ramas, observándose estas permeables, sin segmentos estenóticos ni aneurismáticos. Tampoco se observa hematoma parietal, disecciones ni cambios inflamatorios adyacentes. Corazón de tamaño normal, sin focos de adelgazamiento o hipodensidad del miocardio. Pericardio fino. El origen de las arterias coronarias impresiona normal. No se identifica defectos de llene de la arteria pulmonar ni de sus ramas, en este estudio no dirigido. Pleura sin alteraciones. No se observa adenopatías mediastínicas e hiliares. Tráquea y bronquios principales permeables. Engrosamiento bronquial bilateral. Bronquiectasia varicosa aislada segmentaria apical del lóbulo superior derecho. No se observa focos de condensación pulmonar. Imagen quística aérea subpleural de pared fina, de 25 mm del segmento basal posterior del lóbulo inferior izquierdo, inespecífica. No se observa nódulos pulmonares sospechosos. Esqueleto torácico sin lesiones óseas traumático ni de aspecto agresivo.

Impresión:
Bronquiectasia aislada del lóbulo superior derecho.